TC de tórax

Hallazgos:
Aorta torácica de calibre y trayecto conservados en todos sus segmentos, con calibre máximo de 34 mm en aorta ascendente. Numerosas placas hipodensas parcialmente calcificadas. Vasos supraaórticos permeables, con numerosos placas ateromatosas hipodensas, algunas parcialmente calcificadas, sin estenosis significativas en los segmentos visibles. Tortuosidad de arterias carótidas comunes. Tronco de la arteria pulmonar de calibre normal, mide 28 mm. No se observan defectos de llene en el árbol arterial pulmonar. Corazón aumentado de tamaño, con dilatación biauricular. Calcificaciones en vasos coronarios. Superficies pleurales y pericardio sin alteraciones. En particular no se observan calcificaciones pericárdicas. Árbol traqueo-bronquial principal permeable. No se observa imágenes de condensación. Nódulos pulmonares sólidos bilaterales, el de mayor tamaño de 7 mm en língula. (Imagen 157). Los restantes nódulos pulmonares menores de 5 mm (imágenes 113, 134, 157, 161, 163, 167, 219, 269). Algunos nódulos calcificados, benignos. Leve enfisema centrolobulillar. Esqueleto torácico sin lesiones traumáticas ni infiltrativas evidentes, con disminución de la densidad ósea. Aumento de volumen de la glándula tiroides, con nódulos bilaterales, el de mayor tamaño en lóbulo derecho de 26 mm, con calcificaciones.

Impresión diagnóstica:
Ateromatosis aorto-coronaria y de vasos supraaórticos. Cardiomegalia, con dilatación biauricular. Nódulos pulmonares bilaterales, de naturaleza indeterminada. Leve enfisema pulmonar. Bocio multinodular.